Informe de TC de tórax
Descripción de hallazgos: Artefacto de movimiento respiratorio que dificulta la interpretación. Árbol tráqueo-bronquial principal permeable. No se observa focos de condensación ni nódulos de aspecto ssopechoso. Superficies pleurales y pericardio sin alteraciones. Corazón de tamaño normal. Grandes vasos mediastínicos de trayecto y calibre normales. Tronco de la arteria pulmonar de calibre normal. Calcificaciones parietales aórticas y en vasos coronarios. No se observa linfonodos mediastínicos aumentados de tamaño. Esqueleto torácico sin lesiones destructivas.
Impresión: Ateromatosis aorto-coronaria.